Hallazgos: Árbol traqueobronquial principal permeable. No se observan focos de condensación ni nódulos pulmonares mayores 5 mm. Sin derrame pleural ni engrosamientos pleurales. Aorta torácica y arteria pulmonar de calibre normal. Corazón de tamaño normal, sin derrame pericárdico. No se observan linfonodos mediastínicos aumentados de tamaño. Esqueleto óseo sin lesiones de aspecto agresivo. Escasa cantidad de tejido mamario bilateral.
Impresión: Examen sin hallazgos significativos.